TC de tórax

Descripción de hallazgos:
Árbol traqueo-bronquial principal permeable. Solución de continuidad en la pared traqueal anterior, aproximadamente 40 mm sobre la horquilla esternal y en relación al cartílago cricoides, mide 3 x 4 mm en sus diámetros transverso y longitudinal respectivamente, se continúa con un fino trayecto fistuloso que contiene burbujas de gas, hacía anterior, y contacta en extremo de un tubo, y el drenaje percutáneo ubicados a este nivel. Moderado enfisema de las partes blandas cervicales inferiores y de la pared torácica superior en su aspecto anterior y neumomediastino. Aumento de atenuación de partes blandas peritraqueales cervical inferior y del mediastino anterior, sin colecciones evidentes. Opacidades parchadas en vidrio esmerilado en el pulmón derecho, con aspecto de focos de bronquiolitis. No se observa imágenes de condensación ni nódulos sospechosos. Superficies pleurales y pericardio sin alteraciones. No se observa derrame pleural. Corazón de tamaño normal. Aorta y arteria pulmonar de calibre normal. No se observa adenopatías mediastínicas. Esqueleto torácico sin lesiones traumáticas ni infiltrativas evidentes.

Impresión diagnóstica:
Compatible con fístula anterior de la tráquea cervical, asociado a enfisema de partes blandas regionales y neumomediastino. Opacidades en vidrio esmerilado pulmonares derechas, posiblemente de origen inflamatorio-infeccioso.